Informe de TC de tórax
Hallazgos: Enfisema centrolobulillar destructivo de distribución heterogénea (compromete predominantemente lóbulos superiores). Ambas cisuras pleurales mayores son continuas en toda su extensión, la cisura menor es continua en un 70% aproximadamente. Banda densa periférica en el lóbulo superior derecho. Presenta componente nodular de 12 mm. No se observa linfonodos mediastínicos aumentados de tamaño. Grandes vasos mediastínicos de trayecto y calibre normales. Escasas placas calcificadas en aorta y vasos supraaórticos. Leve dilatación de la aorta ascendente (29 mm). Corazón de tamaño normal.
Impresión diagnóstica: Enfisema centrolobulillar destructivo de distribucion heterogénea. Banda densa en el lóbulo superior derecho con componente nodular por lo que se sugiere controlar.